TC DE TÓRAX

HALLAZGOS:
Árbol tráqueo-bronquial principal permeable. Bronquiectasias en ambos lóbulos inferiores. Grandes vasos mediastínicos de trayecto y calibre normal. Calcificaciones parietales aorticas. Pulmones moderadamente insuflados, sin imágenes de condensación Dos opacidades nodulares en vidrio esmerilado, parcialmente definidas, de 5 mm. en segmento anterior de LSI y de 7mm en segmento lingular inferior. Bandas atelectásicas subsegmentarias en ambos lóbulos inferiores. No se observa derrame pleural. No se observa linfonodos mediastínicos aumentados de tamaño. Corazón de tamaño normal.

IMPRESIÓN DIAGNÓSTICA:
Nódulo pulmonar en vidrio esmerilado izquierdo de naturaleza indeterminada. Ateromatosis aortica